TC de tórax
Descripción de hallazgos: Tráquea con morfología en vaina de sable. Tubo traqueal bien posicionado. Engrosamiento leve de paredes bronquiales. Masa pulmonar sólida lobulada y espiculada entre segmento anterior y posterior del lóbulo superior derecho, que mide 37 x 24 mm. Con uso de contraste esta lesión es levemente heterogénea. Contacta con la superficie pleural con un mínimo engrosamiento a este nivel. El parénquima pulmonar adyacente de características normales. Enfisema pulmonar bilateral centrolobulillar y paraseptal mayor en la regiones superiores. Pequeña opacidad nodular en vidrio esmerilado peribronquial de 7 mm en el segmento lateral del lóbulo medio inespecífica (imagen 152). Leve derrame pleural bilateral y atelectasia parcial de segmentos basales adyacentes. Corazón aumentado de tamaño. No se observa derrame pericárdico. Calcificaciones en vasos coronarios y del plano valvular mitral. Dilatación del tronco de la arteria pulmonar mide hasta 34 mm de diámetro. Resto de los grandes vasos mediastínicos de calibre y trayecto conservados. Placas de ateroma en la pared aórtica, algunas de ellas gruesas y de contorno irregular. No se identifican linfonodos mediastínicos mayores a 10 mm. Pequeños linfonodos paracardíacos. No se observan lesiones óseas infiltrativas. Fractura de la aspecto anterior de la quinta y sexta costilla izquierda, asociado a una lesión traumática del cartílago de la octava costilla. Pequeña hernia hiatal por desplazamiento. Catéter central derecho con extremo distal esbozado en vena cava superior. Sonda enteral avanzada en abdomen.
Impresión: Masa pulmonar derecha de aspecto neoplásico. Leve derrame pleural bilateral y atelectasia pasiva adyacente. Enfisema pulmonar moderado. Dilatación del tronco de la arteria pulmonar. Aterosclerosis aórtica y coronaria.